Tomografía computada de tórax

Hallazgos:
Árbol traqueo-bronquial principal permeable. Areas de engrosamiento septal intra e interlobulillares asociadas a bronquielectasias por tracción y a algunas bronquiectasias, con distribución subpleural en segmentos anteriores de ambos lóbulos superiores, língula y lóbulos inferiores, sin progresión significativa al compararse con estudio del año pasado. No se observa imágenes de condensación ni nódulos sospechosos. Atelectasia subsegmentaria basal izquierda. No se observa derrame pleural ni pericárdico. Corazón de tamaño normal. Calcificaciones en arteria descendente anterior y en arco aórtico. Linfonodos paratraqueales izquierdos de hasta 10 mm, sin cambios. Esqueleto torácico sin lesiones traumáticas ni destructivas. Elementos de fijación en columna lumbar. Dilatación del esófago, sin cambios. Múltiples litiasis renales bilaterales, sin cambios respecto a estudio anterior.

Impresión diagnóstica:
Signos de enfermedad pulmonar intersticial difusa asociado a dilatación esofágica, en el contexto de su enfermedad de base, la cual se observa estable respecto a estudio previo. Atelectasia subsegmentaria basal izquierda. Nefrolitiasis bilaterales.